Informe de TC de tórax

Hallazgos:
Árbol traqueo-bronquial principal permeable. No se observan focos de condensación ni nódulos pulmonares de carácter sospechoso. Bandas retractiles apicales bilaterales, que determinan una disminución de volumen de ambos lóbulos previos, asociados a bronquiectasias - bronquiolectasias por tracción y atelectasias subsegmentarias. Atelectasias subsegmentarias en ambos lóbulos inferiores. Opacidades nodulares en vidrio esmerilado en los segmentos basales del lóbulo inferior derecho.. No se observa derrame pericárdico. Corazón de tamaño normal. Grandes vasos mediastínicos de calibre y trayecto normales, con placas de ateroma calcificadas en el arco aórtico y en las arterias coronarias. Linfonodos mediastínicos calcificados. No se identifican linfonodos aumentados de tamaño. Esqueleto torácico sin lesiones traumáticas ni infiltrativas evidentes.

Impresión:
Bandas retractiles apicales bilaterales, de aspecto cicatricial. Focos de bronquiolitis en el lóbulo inferior derecho.. Ateromatosis aorto-coronaria.